Tomografía computada de tórax
Hallazgos: Traquea y bronquios principales permeables y de calibre normal. Nódulo pulmonar derecho de 2 cm. en el segmento superior apical del lóbulo superior con una gruesa calcificación excéntrica de 1 cm. Enfisema pulmonar centro lobulillar de predominio en las regiones superiores. Moderado derrame pleural derecho asociado a condensación de aspecto atelectásico del lóbulo inferior segmento posterior del lóbulo superior. Derrame pleural izquierdo, una parte de este derrame se ubica en el cisura mayor. Leve condensación de aspecto atelectásico subpleural. Grandes vasos de configuración y calibre normal. Ateromatosis aórtica y elongación de troncos supra aórticos. Corazón aumentado de tamaño. Linfonodos mediastínicos paratraqueales superiores e inferiores aumentados de tamaño de hasta unos 5 cm. El linfonodo subcarinal también se observa aumentado de tamaño mide 1,8 cm. Ateromatosis de arterias coronarias. Glándulas suprarrenales normales. Sonda enteral avanzada hasta el estómago.
Impresión: Enfisema pulmonar. Nódulo pulmonar en el lóbulo superior derecho de aspecto tomográfico indeterminado. Se sugiere considerar estudio con PET-CT Cardiomegalia. Derrame pleural bilateral mayor a derecha y condensación asociada al derrame. Ateromatosis aórtica y de arterias coronarias. Adenopatías mediastínicas.